Hallazgos: Árbol traqueo-bronquial principal permeable. Persiste imagen de impactación mucosa distal en bronquio subsegmentario lateral del lóbulo medio. No se observa imágenes de condensación. No han aparecido nuevos nódulos pulmonares. Pericardio sin alteraciones. No se observa derrame pleural. Corazón de tamaño normal. Grandes vasos mediastínicos de trayecto y calibre conservados. No se observa linfonodos mediastínicos mayores de 10 mm. Esqueleto torácico sin lesiones traumáticas ni infiltrativas evidentes.
Impresión: Control de cáncer de colon operado, sin evidencias de diseminación torácica.